TC de tórax
Hallazgos: Árbol tráqueo-bronquial principal permeable. Severa alteración de la estructura pulmonar observándose opacidades reticulares asociadas a bronquiectasias y bronquiolectasias por tracción de predominio periférico y basal. Se observan además áreas de panalización principalmente en la base derecha y enfisema centrolobulillar y paraseptal, con bulas de hasta 38 mm en el lóbulo medio. Estas alteraciones muestran un predominio periférico y basal, con un gradiente ápico-basal. Superficies pleurales y pericardio sin alteraciones. Corazón con prominencia del VI. Ateromatosis coronaria y calcificación del plano valvular aórtico. Grandes vasos mediastínicos de calibre y trayecto normales. Importante ateromatosis cálcica de la aorta y de troncos supraaórticos con aparente oclusión del lumen de la arteria subclavia izquierda a 19 mm de su origen. Adenopatías calcificadas subcarinales paratraqueales inferiores e hiliares derechas. En el tercio medio del esófago, a nivel subcarinal, impresiona un engrosamiento parietal segmentario. Hernia hiatal por deslizamiento. Signos de daño hepático crónico. Esqueleto torácico sin evidencias de lesiones traumáticas ni destructivas.
Impresión: Enfermedad pulmonar difusa fibrosante con patrón de UIP. Ateromatosis aórtica, coronaria y de troncos supraaórticos, con aparente oclusión de la arteria subclavia izquierda proximal. Posible engrosamiento parietal del tercio medio del esófago que se sugiere estudiar en forma dirigida si clinicamente se justifica. Hernia hiatal por deslizamiento.